Informe de TC de tórax

Hallazgos:
Tráquea y bronquios principales permeables. Nódulo sólido de 5 mm, en el segmento lateral del LM, sin cambios al comparar con estudio previo. No se observan otros nódulos. Vasos mediastínicos de calibre conservado. Corazón de tamaño normal. No se observa derrame pleural ni pericárdico. Calcificaciones en válvula mitral y parietales aórticas. Linfonodos mediastínicos levemente aumentados de tamaño, hasta 8 mm de diámetro menor a nivel paratraqueal derecho, sin cambios. Estructura ósea sin hallazgos significativos.

Impresión:
Nódulo pulmonar de naturaleza indeterminada, sin cambios.